TC de tórax

Antecedentes clínicos:
Fibrosis pulmonar. Daño por tabaco.

Hallazgos:
Tráquea y bronquios permeables. No se identifican focos de condensación. El nódulo del lóbulo inferior derecho mide 6 mm, sin cambios. Persiste enfisema pulmonar centrolobulillar y cambios fibrosos en las regiones superiores. Al comparar con estudio anterior ha aumentado levemente las imágenes quísticas que sugiere panalización y que se confunde con el enfisema. En las regiones basales se observan escasos elementos de fibrosis. Disminuición del vidrio esmerilado periférico. No se han agregado focos de condensación. Superficies pleurales sin engrosamientos o derrame. Aorta torácica de trayecto y calibre conservado. Placas de ateroma en la pared aórtica y arterias coronarias. Arteria pulmonar de calibre conservado. Corazón de tamaño normal. No se observan adenopatías hiliares o mediastínicas. Estructura ósea sin lesiones destructivas o infiltrativas.

Impresión:
Signos de compromiso intersticial con elementos de fibrosis y con leve progresión al comparar con estudio previo. Enfisema pulmonar. Aterosclerosis aórtica y coronaria.